HALLAZGOS:
Árbol traqueo bronquial principal permeable. Pequeña imagen nodular en la pared posterior del bronquio fuente derecho. No se observan imágenes de condensación ni nódulos sospechosos. Bandas atelectásicas bibasales. Superficies pleurales y pericardio sin alteraciones. Corazón de tamaño normal. Grandes vasos mediastínicos de calibre y trayecto normales. Ateromatosis aórtica y coronaria. No se observan linfonodos mediastínicos aumentados de tamaño. Nódulos tiroideos derechos, parcialmente calcificados. Esqueleto torácico sin lesiones traumáticas ni destructivas.

IMPRESIÓN:
Estudio sin evidencias de diseminación intratorácica. Ateromatosis aórtica y coronaria. Nódulos tiroideos derechos.